Tomografía computada de tórax

Descripción de hallazgos:
Vía aérea principal permeable. Leves cambios cicatriciales apicales asociado a focos de engrosamiento pleural en el lóbulo superior derecho, con pequeñas calcificaciones en su espesor. No se observan imágenes de condensación. Pequeños nódulos pulmonares derechos calcificados, benignos. No se observa derrame pleural ni neumotórax. Grandes vasos mediastínicos de trayecto normal. La aorta ascendente se observa de calibre límite superior, mide 39 mm. Corazón de tamaño normal. Linfonodos mediastínicos de tamaño normal. Linfonodo calcificado hiliar izquierdo.

Impresión:
Leves cambios cicatriciales apicales asociado a engrosamiento pleural a derecha.